Hallazgos:
Árbol traqueo-bronquial principal permeable. Pulmones adecuadamente insuflados, sin imágenes de condensación ni sugerentes de focos de contusión pulmonar. No hay signos de neumotórax ni derrame pleural. Corazón de tamaño normal. Grandes vasos mediastínicos de calibre conservado, permeables. Linfonodos mediastínicos de tamaño normal. Fractura conminuta por estallido de los cuerpos vertebrales T8 y T9, sin desplazamiento ni compromiso del canal medular.

Impresión diagnóstica:
Fractura por estallido de octava y novena vértebra dorsal, sin desplazamiento ni compromiso del canal medular.